INFORME DE TC DE TÓRAX

HALLAZGOS:
Árbol traqueo-bronquial principal permeable. En la región anterolateral derecha de la tráquea, se observan múltiples quísticas aéreas que impresionan tener una fina comunicación la tráquea, y que tienden a coalescer en un segmento de 10 x 40 mm en los ejes transverso y longitudinal respectivamente, encontrándose a la altura de los cuerpos vertebrales de C6 y C7 que pueden corresponder a divertículos traqqueales No se observan cambios inflamatorio del tejido adiposo adyacente. Pulmones adecuadamente insuflados, sin imágenes de condensación ni nódulos mayores a 6 mm. No se observa derrame pleural ni pericárdico. Corazón de tamaño normal. Grandes vasos mediastínicos de trayecto y calibre normales. No se observan linfonodos mediastínicos aumentados de tamaño. Esqueleto torácico sin lesiones.

IMPRESIÓN:
Examen sin hallazgos patológicos